Hallazgos: Se obtiene adecuada representación de la arteria pulmonar, ramas principales y segmentarias observándose un defecto de llene central parcialmente oclusivo, que compromete el tercio distal de la arteria interlobar derecha y se extiende parcialmente a rama segmentaria póstero-basal. Trombo parcialmente oclusivo en la rama segmentaria superior del lóbulo inferior derecho. Trombo oclusivo del segmento apicoposterior izquierdo. Arteria pulmonar y ramas principales de calibre conservado. Corazón y restantes estructuras mediastínicas sin alteraciones. No se observan signos de sobrecarga ventricular derecha. Tráquea y bronquios principales de calibre y trayecto conservado. Adecuada expansión de ambos campos pulmonares. Parénquima pulmonar de densidad conservada, no observando focos de condensación ni masas. Nódulo calcificado de 3 mm en el segmento lateral basal del lóbulo inferior derecho. No se observa derrame pleural ni neumotórax.
Impresión: Signos de tromboembolismo pulmonar agudo en los segmentos descritos, sin signos de sobrecarga del ventrículo derecho. Nódulo calcificado del parénquima pulmoanr derecho.